Tomografía computada de tórax

Hallazgos:
Vía aérea central permeable. Grandes vasos mediastínicos de trayecto y calibre conservados, con leve elongación de los troncos supraaórticos. No se observa linfonodos mediastínicos aumentados de tamaño. Corazón de tamaño normal. Foco de condensación del lóbulo inferior derecho, con componente atelectásico. Atelectasia subsegmentaria basal antero medial izquierda. Leve derrame pleural derecho. Ascenso del hemi diafragma derecho.

Impresión:
Foco de condensación con componente atelectásico del lóbulo inferior derecho asociado a leve derrame pleural. Atelectasias subsegmentarias basales izquierdas. Ascenso del hemi diafragma derecho.